Descripción de hallazgos: Vía aérea principal permeable. Nódulos pulmonares en LSI, uno en segmento apicoposterior de 10 mm, y otro en segmento anterior de 6 mm, sin cambios significativos (imágenes 105 y 98). Bronquiectasias por tracción, retículo intralobulillar y engrosamiento septal irregular de predominio hacia las bases y posterior, sin cambios significativos respecto a estudio previo. Al comparar con estudio previo se ha agregado extensa opacidad en vidrio esmerilado, con patrón en mosaico, de distribución central y periférica, sin focos de relleno alveolar. No se observa derrame pleural ni pericárdico. Corazón de tamaño normal. Marcapasos en región pectoral izquierda, con electrodos en aurícula y ventrículo derechos. Reservorio de quimioterapia en el plano subcutáneo pectoral derecho, con extremo distal en la VCS. Grandes vasos mediastínicos de trayecto y calibre normal. El tronco de la arteria pulmonar mide hasta 28 mm. Ateromatosis cálcica del arco aórtico y arterias coronarias. No se observa adenopatías mediastínicas. Nódulos tiroideos hipodensos izquierdos, sin cambios No se observa lesiones óseas traumáticas ni destructivas.
Impresión: Nódulos pulmonares sin cambios al comparar con estudio previo. Enfermedad pulmonar intersticial fibrosa. Aparición de vidrio esmerilado difuso bilateral, que puede estar en contexto de exacerbación de su enfermedad intersticial o toxicidad a quimioterapia. Un compromiso infeccioso parece menos probable, dado el contexto clínico. Nódulos tiroideos izquierdos, sin cambios Ateromatosis aorto-coronarias, sin cambios.